TC de tórax

Hallazgos:
Árbol traqueo-bronquial principal permeable. No identifico imágenes de condensación. No se observan nódulos pulmonares mayores de 4 mm. Pequeño nódulo sólido de 2 mm en el segmento anterior del lóbulo superior derecho (imagen 97). Opacidad nodular de 3 mm y de morfología triangular en segmento basal posterior del lóbulo inferior izquierdo (imagen 227), que puede corresponder un linfonodo intrapulmonar. Superficies pleurales y pericardio sin alteraciones significativas. Corazón de tamaño normal. Calcificaciones en vasos coronarios izquierdos. Grandes vasos mediastínicos de calibre y trayecto conservados. Placas parietales calcificadas en el cayado de la aorta y en origen de arterias subclavias. No se identifican linfonodos mediastínicos mayores de 10 mm. Disminución de la densidad ósea del esqueleto torácico, con algunas imágenes cistoídeas en cuerpos vertebrales dorsales de aspecto no agresivo. No se identifican lesiones infiltrativas evidentes en esqueleto torácico

Impresión diagnóstica:
Pequeño nódulo pulmonar derecho, indeterminado. Ateromatosis aortocoronaria y de vasos supraaórticos.